TOMOGRAFÍA COMPUTADA DE TÓRAX

HALLAZGOS:
Tráquea y bronquios principales permeables. En el parénquima pulmonar se advierte tres lesiones nodulares periféricas, de base pleural, una apical del lóbulo inferior izquierdo, presenta un área de cavitación en su interior, la lesión mide aproximadamente 2 cm y es de límites espiculados, retráctil. Otra de aproximadamente 4 cm en el segmento lateral del lóbulo medio, presenta un área central hipodensa - necrótica y otra lesión representada por un área hipodensa en el espesor de atelectasia pasiva del segmento posterior del lóbulo inferior izquierdo. Bandas parenquimatosas densas de aspecto cicatricial en el segmento lateral del lóbulo inferior derecho y en la língula. Moderado a severo derrame pleural izquierdo biconvexo con un espesor de hasta 5.2 cm., asociado a realce de las hojas pleurales. A nivel del mediastino se aprecia adenopatías periaórticas, subcarinales, paratraqueales superiores e inferiores y en la región pre-aórtica, de hasta 14 mm de diámetro menor, no confluentes. Corazón de tamaño normal, no observo alteraciones pericárdicas. Aorta y arteria pulmonar de calibre normal, permeables.

IMPRESIÓN:
Múltiples focos periféricos de neumonia necrotizante ¿émbolos sépticos? Derrame pleural izquierdo con las características de un empiema. Múltiples adenopatías mediastínicas más probablemente reactivas a proceso infeccioso.